Tomografía computada de tórax
Descripción de hallazgos: Examen realizado sin uso de contraste yodado endovenoso a solicitud de médico tratante lo que limita marcadamente la utilidad de este método diagnóstico. Se realizó adquisición volumétrica con técnica espiral multidetector que abarcó desde la base del cuello hasta senos costofrénicos posteriores. No se usó contraste yodado endovenoso. Tráquea de calibre normal, permeable. Bronquio fuente izquierdo y bronquios segmentarios de calibre y distribución habitual. No identifico bronquio fuente derecho. Silueta cardiotímica ubicada a derecha. No es posible identificar ni definir contornos de los grandes vasos del mediastino, por lo que no es posible concluir la existencia o no de arteria pulmonar y bronquiales a derecha. No identifico imagen sugerente de pulmón derecho. El pulmón izquierdo de leve mayor volumen que lo habitual, sin evidencias de nódulos, masas ni focos de condensación parenquimatosa. Pleuras libres, sin evidencias de derrame. En los segmentos visualizados de abdomen, no se visualiza imagen de riñón izquierdo. Riñón derecho presenta importante dilatación pielocaliciaria. Correlacionar con antecedentes clínicos.